Informe de TC de tórax

Hallazgos:
Se obtiene adecuada opacificación de grandes vasos mediastínicos que son de trayecto habitual. Aorta de calibre y trayecto normal, sin alteraciones, al igual que sus ramas principales. Tronco de arteria pulmonar dilatado mide 3,6 cms. Aumento de tamaño de cavidades cardicas con, relación VD/VI menor a 1, a expensas de dilatación del ventrículo izquierdo Se observa calcificación extensa del pericardio (correlacionar con antecedentes quirúrgicos), no se observa derrame. Amarras esternales metálicas continuas. Árbol tráqueo-bronquial principal permeable. Pulmones bien insuflados, sin sombras de condensación ni nódulos. No se observa derrame pleural. No se observa linfonodos mediastínicos aumentados de tamaño.

Impresión:
Aumento de tamaño de cavidades cardiacas, mayor en ventriculo izquierdo Signos de sobrecarga derecha. Extensa calcificación de pericardio, impresiona corresponder a cambios postquirúrgicos (correlacionar con antecedentes)